INFORME DE TC DE TÓRAX
HALLAZGOS: Vía aérea central permeable. Resolución completa de las opacidades en vidrio esmerilado visualizadas previamente. Lesiones quísticas aéreas bilaterales de hasta 19 mm, sin cambios. No se observan focos de condensación ni nódulos pulmonares sospechosos. Superficies pleurales sin alteraciones. Corazón de tamaño normal. Se ha desarrollado moderado a severo derrame pericárdico. Grandes vasos mediastínicos de trayecto y calibre normal. Tronco la arteria pulmonar mide 30 mm, mayor que estudio previo. Adenopatía paratraqueal superior e inferior derecha y subaórtica de hasta 13 mm. Linfonodos prominentes prevasculares y subcarinales. Persiste hepatomegalia. No se observa lesiones óseas de aspecto agresivo.
IMPRESIÓN: Resolución completa de los focos en vidrio esmerilado de aspecto inflamatorio-infeccioso visualizados previamente. Ha aparecido moderado a severo derrame pericárdico asociado a adenopatías mediastínicas. Leve dilatación del tronco la arteria pulmonar, no visible en estudio previo, que puede traducir hipertensión pulmonar. Hepatomegalia sin cambios.